DESCRIPCIÓN DE HALLAZGOS:
Árbol traqueo-bronquial principal permeable. No se observa focos de condensación. Pequeño nódulo de 3 mm de diámetro en segmento basal posterior derecho. No se observa derrame pleural ni pericárdico. Corazón de tamaño normal. Grandes vasos mediastínicos de calibre y trayecto conservados. No se observa linfonodos mediastínicos de tamaño mayor a 10 mm de diámetro. Esqueleto torácico sin lesiones traumáticas ni infiltrativas.

IMPRESIÓN:
Sin hallazgos significativos.